Hallazgos: Tráquea y bronquios permeables, de calibre conservado. Parénquima pulmonar sin foco de condensación. Bandas atelectásicas basales bilaterales. Algunos focos de baja atenuación en los lóbulos superiores y lóbulo medio. Grandes vasos mediastínicos de trayecto y calibre normal. Corazón de tamaño normal. Leve derrame pericárdico. Linfonodos hiliares y mediastínicos sin alteraciones. Bocio difuso. No se observan lesiones óseas.
Impresión: Bandas atelectásicas basales. Signos sugerentes de atrapamiento aéreo. Leve derrame pericárdico.